Informe de TC de tórax
Hallazgos: Se obtiene contraste adecuado de la arteria pulmonar y sus ramas. El tronco de la arteria pulmonar se observa de calibre normal. Los defectos de llene sugerentes trombo en las ramas del lóbulo inferior derecho, lóbulo inferior izquierdo y apical del lóbulo superior derecho han desaparecido. No han aparecido nuevas imágenes de trombo. Cámaras cardíacas de tamaño normal. Relación ventrículo derecho-ventrículo izquierdo menor a 1. No se observan focos de condensación. Algunas bandas atelectásicas en el lóbulo inferior derecho. Arbol traqueobronquial principal permeable. No se observa linfonodos mediastínicos aumentados de tamaño.
Impresión diagnóstica: Examen sin evidencias de tromboembolismo pulmonar.